TC de tórax
Descripción de hallazgos: Árbol tráqueo-bronquial principal permeable. Aorta alongada y tortuosa Pulmones bien insuflados, sin sombras de condensación ni nódulos. No se observa derrame pleural. No se observa linfonodos mediastínicos aumentados de tamaño. Corazón de tamaño normal. Imágenes aereas adyacentes a pleura en apices pulmonares y base derecha